TC de tórax

Descripción de hallazgos:
Arbol traqueobronquial principal permeable. A atelectasia cicatricial y bronquiectasias arrosariadas y quísticas en el segmento anterior del lóbulo superior derecho y en menor cuantía en el segmento apicoposterior izquierdo. En el lóbulo superior derecho se observa imagen de ocupación del espacio aéreo peribronquial, con algunas calcificaciones en su espesor. También se observan bronquiectasias en los lóbulos inferiores, asociado a engrosamiento bronquial. Opacidades nodulares de distribución peribronquial, con atenuación en vidrio esmerilado y algunas con morfología de árbol en brotes. Enfisema centrolobulillar bilateral. Banda cicatricial en el lóbulo inferior derecho y placa pleural calcificada. Zona de menor atenuación en el parénquima con disminución de la vascularización en esta zonas. No se observa derrame pleural. Aorta con calcificaciones parietales. Arteria pulmonar de calibre normal. Placas cálcicas en la arteria coronaria. Dilatación de arterias bronquiales. No se observan linfonodos hiliares o mediastínicos aumentados de tamaño. Nódulos tiroideos, mayor de ellos a izquierda de 19 mm. No se observan lesiones óseas. Secuela de fractura en los arcos costales anteriores derechos quinto, sexto y séptimo

Impresión:
Cambios cicatriciales y bronquiectasias los lóbulos superiores compatible con secuelas de TBC. Signos de bronquiolitis constrictiva. Bronquiectasias bilaterales y signos inflamatorios bronquiales. Numerosas opacidades nodulares peribronquiales bilaterales compatibles con un compromiso infeccioso. No es posible descartar una reactivación de su enfermedad.